TC DE TÓRAX

DESCRIPCIÓN DE HALLAZGOS:
Árbol traqueo bronquial principal permeable. Múltiples nódulos bilaterales, con distribución al azar, de mayor tamaño que en examen previo, por ejemplo, un nódulo del segmento basal posterior del lóbulo inferior derecho de 14 mm medía 11 mm (imagen 114) y un nódulo del segmento superior del lóbulo inferior derecho subpleural de 10 mm medía 6 mm (imagen 64). Cambios fibróticos focales periosteofíticos en el lóbulo inferior derecho. Bandas parenquimatosas bilaterales de aspecto residual. No se observa derrame pleural ni pericárdico. Corazón de tamaño normal. Calcificaciones coronarias. Grandes vasos mediastínicos de trayecto y calibre normal, con algunas placas calcificadas aorticas y de troncos supraaórticos. Linfonodos mediastínicos menores de 10 mm. Pequeña hernia hiatal por deslizamiento. No se observa lesiones óseas destructivas. Secuelas de fracturas costales derechas.

IMPRESIÓN DIAGNÓSTICA:
Control Ca tiroideo, con múltiples nódulos pulmonares compatibles con implantes secundarios, de mayor tamaño que en examen previo. Ateromatosis aortocoronaria y de troncos supraaórticos. Pequeña hernia hiatal.